INFORME DE TC DE TÓRAX
HALLAZGOS: Tráquea y bronquios principales permeables. El examen confirma la presencia de un nódulo subpleural triangular en el segmento basal anterior del lóbulo inferior derecho, de 4 mm. No se observa nódulos sospechosos. No hay áreas de condensación ni compromiso intersticial. En el mediastino no se ve adenopatías. La aorta y la arteria pulmonar son de calibre normal, hay calcificaciones coronarias extensas. Corazón de tamaño normal. No hay alteraciones del pericardio. Foco torácico de características normales. Parénquima tiroideo levemente heterogéneo.
IMPRESIÓN: Nódulo pulmonar del lóbulo inferior derecho cuyas características son sugerentes de un linfonodo intra pulmonar. Aspecto heterogéneo de glándula tiroides, se sugiere caracterizar con ultrasonido. Ateromatosis coronaria.